Hallazgos:
Se logra adecuado contraste de arteria pulmonar y ramas segmentarias. Defectos de llene centrales compatibles con trombos en ramas para el lóbulo medio y segmento basal anterior del lóbulo inferior derecho. Arteria pulmonar a nivel de la bifurcación de calibre normal. Cámaras cardiacas de tamaño normal, sin desviación de septo y con relación VD/VI menor a 1. Aorta de calibre normal, con placas de ateroma hipodensas en pared aórtica, especialmente en arco. Árbol tráqueo-bronquial principal permeable. No se observa imágenes de condensación. Tenue área de vidrio esmerilado peribroncovascular en el segmento apical del lóbulo superior derecho, inespecífica. Finas bandas parenquimatosas en los lóbulos superiores, de aspecto residual. Discreto engrosamiento bibasal de los septos interlobulillares. No se observa derrame pleural. No se observa linfonodos mediastínicos aumentados de tamaño. Hernias diafragmáticas posteriores bilaterales con contenido adiposo.

Impresión diagnóstica:
Tromboembolismo pulmonar derecho de aspecto agudo, sin evidencias de sobrecarga del ventrículo derecho. Ateromatosis aórtica.